Descripción de hallazgos: Ascenso del hemidiafragma derecho. Árbol tráqueo-bronquial principal permeable. Respecto a examen previo, han desaparecido las áreas de relleno alveolar de la periferia de los lóbulos inferiores. Actualmente, se observa un foco de condensación peribroncovascular en el lóbulo inferior derecho y atelectásicas subsegmentarias bibasales. Opacidad alargada adyacente a la cisura mayor derecha. Ha aparecido una opacidad nodular de densidad mixta en la periferia del segmento apical del lóbulo superior derecho de aproximadamente 15 mm en su eje mayor. Algunos nódulos pulmonares en el lóbulo inferior izquierdo menores de 4 mm. Grandes vasos mediastínicos de calibre normal. Como variante, la arteria carótida común izquierda se origina del tronco arteria braquiocefálico. Corazón de tamaño normal. No se observa derrame pleural. No se observa linfonodos mediastínicos aumentados de tamaño.
Impresión: Opacidad nodular mixta en el lóbulo superior derecho que puede corresponder a implante, se sugiere controlar en 4-6 semanas. Foco de condensación peribroncovascular atelectásico del lóbulo inferior derecho.